TOMOGRAFÍA COMPUTADA DE TÓRAX
HALLAZGOS: Tráquea y bronquios principales permeables. Pulmones bien insuflados, sin imágenes de condensación ni nódulos. Basnas atelectásicas en lóbulo y medio e inferior izquierdo. No se observa derrame pleural. No se observa linfonodos mediastínicos aumentados de tamaño. Grandes vasos mediastínicos de trayecto y calibre normal. Corazón de tamaño normal.
IMPRESIÓN: Examen sin hallazgos de significado patológico.